Tomografía computada de tórax
Hallazgos: Árbol traqueo-bronquial principal permeable. No se observa imágenes de condensación ni nódulos sospechosos. Leve enfisema pulmonar, de predominio centroacinar en lóbulos superiores y paraseptal en lóbulos inferiores. Superficies pleurales y pericardio sin alteraciones. Corazón de tamaño normal. Grandes vasos mediastínicos de trayecto y calibre normal. No se observa linfonodos mediastínicos aumentados de tamaño. Fracturas del cuarto al octavo arco anteriores derechos, con signos de consolidación en evolución, sin desplazamiento significativo de los segmentos óseos.
Impresión diagnóstica: Leve enfisema pulmonar. Fracturas costales derechas.